TC de tórax

Hallazgos:
Tráquea y bronquios principales permeables. No se observa focos de condensación pulmonar. No han aparecido nódulos pulmonares mayores de 5 mm. Superficie pleural y pericárdica sin alteraciones evidentes. Corazón de tamaño normal. Calcificaciones en arterias coronarias y en el plano valvular aórtico. Grandes vasos mediastinicos de calibre y trayecto habituales. No han aparecido linfonodos mediastinicos aumentados de tamaño. No se identifican lesiones óseas traumáticas ni destructivas. Cambios de esófago entero anastomosis, ascendida al tórax, sin variaciones.

Impresión:
Sin evidencia de diseminación intratorácica. Ateromatosis coronaria.